Hallazgos: Árbol traqueo-bronquial principal permeable. Pulmones sin imágenes de condensación. Al menos 8 pequeños nódulos pulmonares bilaterales, el de mayor tamaño mide hasta 4 mm, es de forma triangular con base pleural con aspecto de linfonodo en el segmento superior del LID (imagen 128). Cisura accesoria completa en el lóbulo superior izquierdo, delimitando la língula, como variante anatómica. Superficies pleurales y pericardio sin alteraciones. Corazón de tamaño normal. Grandes vasos mediastínicos de trayecto y calibre normales. No se observa linfonodos mediastínicos aumentados de tamaño. Linfonodos hiliares bilaterales de hasta 6 mm. Linfonodos axilares bilaterales levemente aumentados de tamaño hasta 10 mm, de morfología redondeada. Esqueleto torácico sin lesiones.
Impresión: Pequeños nódulos pulmonares bilaterales, de aspecto inespecífico. Pequeñas adenopatías axilares bilaterales.